Hallazgos:
Examen técnicamente limitado por artefacto en relación al movimiento respiratorio. Se logra buena opacificación de la arteria pulmonar y sus ramas. No se observan defectos de llene en el árbol arterial pulmonar compatibles con trombos. Tronco de la arteria pulmonar de 22 mm de diámetro. Cámaras cardiacas de tamaño conservado, con relación VD/VI < 1. Pericardio sin alteraciones. Grandes vasos mediastínicos sin alteraciones. No se identifican linfonodos mediastínicos aumentados de tamaño. Leve derrame pleural izquierdo. Tráquea y bronquios derecho permeables. Ocupación completa del bronquio izquierdo por contenido con densidad de partes blandas. Permeabilidad de la vía aérea a nivel de los bronquios segmentarios de la língula y subsegmentarios del lóbulo inferior izquierdo. Engrosamiento peribronquial. Impresiona disminución de calibre de la vasculatura correspondiente a los segmentos hipoventilados. Extenso vidrio esmerilado parchado, que respeta parcialmente el segmento basal medial del lóbulo inferior derecho, donde se observa una lesión de aspecto quístico, lobulado, de paredes lisas y sin evidencia de nódulos. Algunas imágenes periféricas de relleno alveolar en los segmentos superior, basal lateral y basal posterior del lóbulo inferior derecho Opacidades centrolobulillares mal definidas, que se acompaña de árbol en brote e imágenes de relleno alveolar más confluentes, periféricas, vidrio esmerilado parchado y engrosamiento de los septos interlobulillares de los segmentos basal lateral y basal posterior del lóbulo inferior izquierdo. Bandas atelectásicas en el lóbulo medio. Rectificación de la columna, que presentan leves cambios degenerativos.

Impresión:
Examen sin evidencias de tromboembolismo pulmonar agudo. Obstrucción del bronquio izquierdo, con disminución de la expansión pulmonar de este lado y disminución compensatoria del calibre vascular. Considerar aspiración o presencia de cuerpo extraño. Engrosamiento peribronquial difuso, reflejando enfermedad de la vía aérea. Signos de bronquiolitis de probable etiología infecciosa, con mayor compromiso de los segmentos basales de ambos lóbulos. Vidrio esmerilado extenso difuso, inespecífico.